Tomografía computada de tórax
Descripción de hallazgos: Árbol traqueo-bronquial principal permeable. Pericardio sin alteraciones. Pulmones parcialmente insuflados, áreas parcheadas de atrapamiento aereo, leve engrosamiento peribroncovascular basal bilateral y atelectasias subsegmentarias a izquierda. No se observan nódulos mayores a 2 mm. Escaso derrame pleural izquierdo. Corazón de tamaño aumentado. Grandes vasos mediastínicos de trayecto y calibre normales. Arteria pulmonar mide 24 mm. Ateromatosis calcificada aórtica Adenopatias mediastínicas, la mayor paratraqueal derecha de 27 mm x 14 mm. Esqueleto torácico sin lesiones.
Impresión diagnóstica: Áreas parcheadas de atrapamiento aereo asociado a leve engrosamiento peribroncovascular basal bilateral. Cardiomegalia. Escaso derrame pleural izquierdo. Atelectasias subsegmentarias a izquierda. Adenopatias mediastínicas.